TC de tórax
Hallazgos: Arbol tráqueo bronquial principal permeable. Pulmones adecuadamente insuflados, sin imágenes de condensación. Se observan dos imágenes nodulares de 3 mm., una en el segmento apical del lóbulo superior derecho (imagen 49), y otra en el segmento superior del lóbulo inferior derecho (imagen 81). De aspecto indeterminado. Superficies pleurales y pericardio sin alteraciones. Corazón de tamaño normal. Grandes vasos mediastínicos de trayecto y calibre normales. No se observan linfonodos mediastínicos aumentados de tamaño. Aumento de tamaño difuso de la glándula tiroides. Pequeña hernia en el aspecto posterior del hemidiafragma izquierdo de contenido graso, sin significado patológico. Esqueleto torácico sin lesiones.
Impresión diagnóstica: Pequeños nódulos pulmonares de aspecto indeterminado. Bocio.